TC DE TÓRAX
DESCRIPCIÓN DE HALLAZGOS: Árbol traqueo bronquial principal permeable. Leve engrosamiento bronquial bilateral. No se observan imágenes de condensación ni nódulos. Banda atelectásica subsegmentarias de ambos lóbulos inferiores. Leve enfisema centrolobulillar en lóbulo superior e inferior derecho. Leve patrón en mosaico que sugiere cambios obstructivos de la vía aérea. Superficies pleurales y pericardio sin alteraciones. Corazón aumentado de tamaño. Grandes vasos mediastínicos de trayecto normales. Aorta ascendente de 44 mm de diámetro, el tronco de la arteria pulmonar mide 30 mm. No se observan linfonodos mediastínicos aumentados de tamaño. Espondilosis dorsal. Aplastamiento parcial del cuerpo vertebral de T6.
IMPRESIÓN: Cardiomegalia. Leve aumento de calibre de la arteria pulmonar. Dilatación de aorta ascendente. Hallazgos sugerentes de cambios obstructivos de la vía aérea.